Hallazgos:
Tráquea y bronquios principales principales permeables. Traqueocele pequeño en el aspecto posterolateral derecho de la tráquea, sin signos de complicación. No se identifican focos de condensación ni nódulos pulmonares de aspecto sospechoso. Opacidad nodular en lóbulo medio de 6 mm de morfología poligonal, con aspecto de un linfonodo intrapulmonar. Superficies pleurales y pericardio sin alteraciones. Corazón de tamaño normal. Grandes vasos mediastínicos de calibre normal y permeables. No identifico linfonodos mediastínicos ni axilares mayores de 10 mm. Esqueleto torácico sin lesiones de agresivas evidentes. Pequeña imagen cistoidea en cuerpo del esternón que puede corresponder a un quiste subcondral. Secuela de fractura consolidada del segundo arco costal anterior derecho. Pequeño nódulo tiroideo hipodenso de 4 mm en lóbulo izquierdo.

Impresión diagnóstica:
Examen torácico sin hallazgos patológicos significativos. Nódulo tiroideo izquierdo.